Tomografía computada de tórax

Hallazgos:
El árbol tráqueo bronquial principal se observa permeable. Pulmones bien insuflados, sin condensacion ni nodulos. Corazón de tamaño normal. Aorta toráxica, troncos arteriales supra aorticos y arteria pulmonar de calibre normales. No observo derrame pericárdico ni derrame pleural. No observo linfonodos mediastínicos aumentados de tamaño. Fractura del 4° arco costal. Calcificaciones de ambas glandulas suprarrenales.

Impresión:
Fractura del 4° arco costal, no desplazada.